DESCRIPCIÓN DE HALLAZGOS: Tráquea y bronquios principales permeables. No se observa focos de condensación pulmonar ni nódulos mayores a 4 mm. En la língula inferior y en los segmentos basales del lóbulo inferior izquierdo se observa parénquima de menor densidad con significativa disminución del número de las estructuras vasculares. Pleura y pericardio sin alteraciones. Corazón de tamaño normal. No se observa linfonodos mediastínicos ni hiliares mayores a 10 mm. No se observa lesiones óseas destructivas. Lesión hipodensa en el arco posterior de la novena costilla derecha de aspecto no agresivo, sin cambios. Nódulo tiroideo derecho hipodenso de 12 mm. Catéter venoso central con reservorio en hemitórax superior derecho y extremo distal en vena cava superior. Signos de esófago - entero anastomosis.
IMPRESIÓN: Examen sin evidencias de diseminación en el tórax. Los hallazgos descritos en língula y lóbulo inferior izquierdo pueden estar en contexto de bronquiolitis constrictiva. Nódulo tiroideo derecho.